Hallazgos:
Vía aérea central permeable, con abundantes secreciones en el lumen de la tráquea y bronquios fuentes, especialmente a derecha. Tubo traqueal a aproximadamente 73 mm de la carina. Pulmones hipoinsuflados. Condensación y atelectasia de gran parte de los lóbulos inferiores. Leve derrame pleural izquierdo. Neumotórax laminar bilateral. Grandes vasos mediastínicos de calibre conservado, con placas de ateroma calcificadas parietales aórticas y en troncos supraaórticos. Catéter yugular derecho con extremo en vena cava superior. Corazón aumentado de tamaño. Extensas calcificaciones en arterias coronarias. Prótesis valvular aórtica. Clips de revascularización miocárdica. No se observa derrame pericárdico. Linfonodos mediastínicos de tamaño normal. Cuatros tubos de drenaje, dos en mediastino anterior y uno en cada espacio pleural. No se observa colecciones mediastínicas. Sonda enteral con extremo infradiafragmático. Alambres de cerclajes esternales continuos. Electrodos epicárdicos. Moderada cantidad de líquido libre peritoneal. Vesícula biliar parcialmente distendida, con algunos cálculos en su lumen.

Impresión:
Condensación y atelectasia de los lóbulos inferiores. Leve derrame pleural izquierdo. Ateromatosis cálcica aórtica, de troncos supraaórticos y de arterias coronarias.